Tomografía computada de tórax
Descripción de hallazgos: Artefacto por movimiento respiratorio que disminuye la calidad de imagen. Vía aérea principal permeable. Tubo traqueal en posición baja, con extremo distal a 10 mm de la carina. Focos de condensación - atelectasia en los segmentos basales de los lóbulos inferiores. No se observa nódulos morfología sospechosa. Líquido pleural laminar bilateral. Leve dilatación del tronco arteria pulmonar, mide 32 mm. Aorta torácica de trayecto tortuoso. Calcificaciones parietales aórticas y en troncos supraaórticos. Catéter central yugular izquierdo con extremo distal en vena cava superior. Corazón de tamaño normal. Calcificaciones en el anillo mitral y en el plano valvular aórtico. No se observa derrame pericárdico. Sonda enteral avanzada a abdomen. No se observaron adenopatías. Secuelas de fracturas costales bilaterales. Alteración difusa de la densidad ósea, puede estar en contexto de nefropatía crónica.
Impresión diagnóstica: Focos de condensación - atelectasia bibasales. Dilatación de la arteria pulmonar. Ateromatosis aórtica. Tubo traqueal en posición baja.